Informe de TC de tórax

Hallazgos:
Árbol traqueo-bronquial principal permeable. No se observan imágenes de condensación ni nódulos sospechosos. Superficies pleurales sin alteraciones. Aumento de tamaño de la aurícula derecha. Grandes vasos mediastínicos de trayecto y calibre normales. No se observan linfonodos mediastínicos aumentados de tamaño. Esqueleto torácico sin lesiones traumáticas ni infiltrativas evidentes. Lesión quística en la cola del páncreas. Pequeña hernia hiatal por deslizamiento.

Impresión:
Examen sin evidencias de diseminación intratorácica. Cardiomegalia a expensas de crecimiento auricular izquierdo. Lesión quística en la cola del páncreas. Se sugiere estudio dirigido.